Tomografía computada de tórax
Descripción de hallazgos: Examen técnicamente adecuado, con buena opacificación de la arteria pulmonar y sus ramas. No se observan defectos de llene en el árbol arterial pulmonar compatibles con trombos. Tronco de la arteria pulmonar de 29 mm de diámetro. Cámaras cardíacas de tamaño conservado, con relación VD/VI menor a uno. Resto de los grandes vasos mediastínicos sin alteraciones. Origen bovino de la arteria carótida común izquierda. No se observan linfonodos mediastínicos aumentados de tamaño. Leve derrame pericárdico. Moderado derrame pleural, mayor que en estudio anterior. Arbol tráqueo-bronquial principal permeable. Pulmones hipoinsuflados, se observa extensas condensaciones y atelectasia de ambos lóbulos inferiores y opacidades en relleno alveolar en ambos lóbulos superiores. Banda atelectásica en el lóbulo medio. No se observan signos de neumotórax. Severa escoliosis toraco-lumbar que altera la anatomía normal. Elementos de osteosíntesis en columna torácica.
Impresión diagnóstica: Examen sin evidencias de tromboembolismo pulmonar. Foco de condensación y atelectasia en ambos lóbulos inferiores y focos de relleno alveolar en lóbulos superiores, de posible origen inflamatorio-infeccioso. Banda atelectásica en el lóbulo medio. Moderado derrame pleural. Leve derrame pericárdico. Severa escoliosis toraco-lumbar con elementos de osteosíntesis.